TC de tórax

Descripción de hallazgos:
Tráquea y bronquios principales permeables, de calibre conservado. Parénquima pulmonar sin imágenes de condensación, ni nódulos sospechosos. No se observa derrame pleural. Corazón de tamaño normal. No se observa derrame pericárdico. Grandes vasos mediastínicos de calibre y trayecto normales. No se observa linfonodos mediastínicos aumentados de tamaño. Persiste aumento de tamaño del timo, sin variación significativa en comparación a exámenes previos. Esqueleto torácico sin lesiones óseas destructivas.

Impresión:
Examen sin evidencias diseminación intra torácica de primario conocido.